DESCRIPCIÓN DE HALLAZGOS:
Árbol tráqueo-bronquial principal permeable. Pulmones hipoinsuflados, sin imágenes de condensación ni nódulos. Atelectasias en el lóbulo inferior izquierdo. Densidades en vidrio esmerilado con aspecto de patrón en mosaico, posiblemente causadas por hipoinsuflación. Nódulo sólido de 3 mm en el segmento posterior del lóbulo superior derecho. No se observa derrame pleural. No se observa linfonodos mediastínicos aumentados de tamaño. Corazón de tamaño normal. Grandes vasos mediastínicos de trayecto y calibre normal. Defecto de llene en la rama de la arteria pulmonar para el segmento ápico posterior del lóbulo superior izquierdo. Sonda esofágica avanzada hasta estómago.

IMPRESIÓN:
Signos de tromboembolismo pulmonar segmentario sin evidencias de sobrecarga derecha. Banda atelectásica basal izquierda. Pequeño nódulo sólido pulmonar derecho de naturaleza indeterminada.